Hallazgos:
Árbol traqueo-bronquial principal permeable. Pulmones poco insuflados, sin imágenes de condensación ni nódulos sospechosos. Derrame pleural leve bilateral. Atelectasias pasivas de segmentos posteriores de ambos lóbulos inferiores. Corazón de tamaño normal. No se observa derrame pericárdico. Grandes vasos mediastínicos de trayecto y calibre normales. Adenopatías paratraqueales y subcarinales de hasta 10 mm no confluentes, inespecíficas. Esqueleto torácico sin lesiones.

Impresión:
Leve derrame pleural bilateral asociado a atelectasias pasivas. Adenopatías mediastínicas, inespecíficas.